Informe de TC de tórax

Descripción de hallazgos:
Árbol traqueo-bronquial principal permeable. No se observan focos de condensación. Atelectasia casi completa del lóbulo inferior derecho y bandas atelectásicas subsegmentarias del lóbulo inferior izquierdo. Derrame pleural derecho moderado con densidad de 40 UH, sin signos de loculación. Grandes vasos mediastínicos de trayecto y calibre habituales. No se observan linfonodos mediastínicos mayores de 10 mm. Corazón de tamaño normal, sin derrame pericárdico. Estructura ósea sin lesiones de aspecto agresivo.

Impresión diagnóstica:
Moderado derrame pleural derecho denso, con atelectasia pasiva casi completa del lóbulo inferior derecho. Bandas atelectásicas subsegmentarias basales izquierdas.